HALLAZGOS:
Glándula tiroidea aumentada de tamaño y heterogenea, sin variación significativa en comparación a examen previo. Árbol tráqueo-bronquial principal permeable. Grandes vasos mediastínicos de trayecto y calibre normal. Destaca discreta elongación del tronco arterial braquio cefálico derecho, sin cambios. Pulmones bien insuflados, sin evidencias de condensación. Nódulo calcificado de 6 mm. en el segmento apical del lóbulo superior del pulmón derecho. Pequeño nódulo de 2 mm. en el segmento superior del lóbulo inferior del pulmón derecho, estable en tamaño. No se observa linfonodos mediastínicos mayores a 10 mm. Fina banda atelectásica anterior derecha. Densidades subpleurales en lingula y ambos lóbulos inferiores de aspecto hipoventilatorias. Corazón de tamaño normal.

IMPRESIÓN DIAGNÓSTICA:
Examen sin evidencias de diseminación intratorácica de su enfermedad de base. Bocio multinodular, sin variación significativa.